Informe de TC de tórax

Hallazgos:
Examen limitado por artefacto de movimiento durante toda la adquisición. Árbol tráqueo-bronquial principal permeable. Grandes vasos mediastínicos de trayecto y calibre normal. Calcificaciones parietales de la aorta Pulmones bien insuflados, sin imágenes de condensación, con múltiples nódulos y masas de distribución al azar en ambos campos, de hasta 35 mm en el segmento apical del LSD. No se observa derrame pleural. No se observan linfonodos mediastínicos aumentados de tamaño. Múltiples lesiones escleróticas en cuerpos vertebrales torácicos. Fracturas arco posterior derecho de la séptima y octava costilla, de aspecto antiguo. Corazón de tamaño normal.

Impresión diagnóstica:
Múltiples nódulos y masas pulmonares y lesiones óseas compatibles con implantes secundarios. Fracturas costales de aspecto antiguo. Ateromatosis aórtica.